TOMOGRAFÍA COMPUTADA DE TÓRAX
DESCRIPCIÓN DE HALLAZGOS: Cerclaje metálico esternal. Tráquea y bronquios principales de calibre conservado y permeables. Aorta, tronco de arteria pulmonar, y vasos supra-aórticos de calibre conservado. No se demuestra calcificación aortica significativa. Silueta cardiaca aumentada de tamaño. Calcificación valvular mitral. Llama la atención acentuada dilatacion de la aurícula derecha. No se observa derrame pericárdico. El pericardio en los segmentos evaluables es fino (menos de 2 mm. ) y no calcificado. Hay un contacto amplio entre el ventrículo derecho y el esternon, en esta área se pierden los planos adiposos epicardico y epipericardico, por lo que no se delimita el pericardio. Linfonodos paratraqueales superiores e inferiores y aorto-pulmonares, el mayos de ellos de 12 mm. Parénquima pulmonar de adecuada densidad. Nódulo en vidrio esmerilado, de 7 mm, en el segmento lateral del lóbulo medio. Nódulo sub-pleural, de 2 mm, en el segmento lateral del lóbulo medio. Nódulo de 5 mm, en el segmento posterior del lóbulo inferior izquierdo. Atelectasias lineales en segmento anterior del lóbulo inferior derecho. Atelectasia pasiva en segmento posterior del lóbulo inferior derecho. Derrame pleural bilateral leve, mayor a derecha. Pequeños nódulos calcificados menores de 2 mm, en segmento anterior del lóbulo inferior derecho.
IMPRESIÓN: Cardiomegalia, amplio contacto del ventrículo derecho con el esternon. Pequeños nódulos pulmonares bilaterales de naturaleza indeterminada. Derrame pleural bibasal, mayor a derecha.